Informe de TC de tórax
Hallazgos: Examen técnicamente adecuado, con buena opacificación de la arteria pulmonar y sus ramas. No se observan defectos de llene en el árbol arterial pulmonar compatibles con trombos. Tronco de la arteria pulmonar de 29 mm de diámetro. Cámaras cardiacas de tamaño conservado, con relación VD/VI < 1. Ateromatosis cálcica aorto-coronaria y de los vasos supra aorticos. Adenopatía paratraqueal inferior izquierda que mide 10 mm en su eje menor. Superficies pleurales y pericardio sin alteraciones. Árbol traqueo-bronquial principal permeable. Engrosamiento bronquial bilateral mayor en la regiones inferiores, con secreciones endobronquiales. Focos de condensación y vidrio esmerilado de distribución peribronquial más evidentes en el pulmón derecho. Condensaciones basales posteriores y bandas atelectasicas basales bilaterales Imágenes quísticas periféricas inferiores que deben corresponder a enfisema o leve fibrosis. Quiste aéreo pulmonar asilado de 48 mm de diámetro en el segmento apical del LII. Enfisema pulmonar centrolobulillar y paraseptal de predominio superior. Fracturas por aplastamiento con acuñamiento anterior de los cuerpos vertebrales de T7 y T12, sin compromiso de los elementos posteriores.
Impresión: Examen sin evidencias de tromboembolismo pulmonar. Signos inflamatorios bronquiales y focos de condensación bilaterales compatibles con un compromiso infeccioso Enfisema pulmonar Ateromatosis aorto-coronaria. Fracturas degenerativas de los cuerpos vertebrales de T7 y T12.